Tomografía computada de tórax
Hallazgos: Engrosamiento parietal y extensa calcificación parietal aórtica, que compromete toda la aorta torácica y la región visible de aorta abdominal. No se observan imágenes de úlceras o trombos o en la pared aórtica. Ateromatosis de los troncos supra-aórticos con disminución del calibre de arterias carótida y subclavia izquierda, no significativo. Las ramas visibles de la aorta abdominal se observan permeables. Las medidas de la aorta son las siguientes. · Raíz aórtica: 32 mm. · Aorta ascendente: 42 mm. · Aorta descendente proximal: 27 mm. · Aorta abdominal supra renal: 19 mm. · Aorta infrarrenal: 12 mm. Calcificaciones en arterias coronarias. En la circulación pulmonar destaca importante disminución del calibre de arteria pulmonar derecha, asociado a engrosamiento parietal y calcificaciones. No se observa la arteria para el lóbulo medio y lóbulo inferior derecho, y la circulación a estos lóbulos se realiza por la circulación bronquial. La arteria para el lóbulo superior derecho se observan permeables y de calibre normal. También se observa disminución de calibre de la arteria pulmonar izquierda, de menor magnitud, irregular, con estenosis proximal de arterias para el LID. La estenosis se asocia también a engrosamiento parietal, asimétrico, de aspecto secuelar. Dilatación de arterias segmentarias en el pulmón izquierdo. Corazón aumentado de tamaño, a expensas principalmente de las cavidades izquierdas. Dilatación de arterias broquiales. No se observan adenopatías hiliares o mediastínicas. Tráquea y bronquios permeables, de calibre normal. Disminución de volumen y patrón reticular en el lóbulo medio y lóbulo inferior derecho. No se observan focos de condensación ni nódulos sospechosos. Superficies pleurales normales.
Impresión diagnóstica: Engrosamiento y extensa calcificación parietal aórtica y engrosamiento parietal, que puede ser de origen arteriosclerótico asociado a secuelas de una vasculitis. Estenosis de arterias pulmonares mayor a derecha, asociado a engrosamiento parietal que puede ser secuelas de una vasculitis. Cardiomegalia. Disminución de volumen y cambios fibrosos en lóbulo medio y lóbulo inferior derecho.